TC de tórax
ANTECEDENTES: Trombosis venosa mesentérica en su onceavo día post operatorio. Desaturación aguda. Descartar TEP. Se rescata antecedente de estudios anteriores: COVID en julio de 2020. HALAZGOS: Examen técnicamente adecuado, con buena opacificación de la arteria pulmonar y sus ramas. No se identifican defectos de llene en el árbol arterial pulmonar que sean compatibles con trombos. El tronco de la arteria pulmonar mide 25 mm. Corazón de tamaño normal, sin signos de sobrecarga cardíaca derecha. No se observa derrame pericárdico. Calcificaciones coronarias. Restantes grandes vasos mediastínicos de trayecto y calibre habitual. Ateromatosis calcificada del arco aórtico y aorta descendente. Adenopatías hiliar derecha y subcarinal, de hasta 10 mm y linfonodos prominentes paratraqueales inferiores derechos e hiliar derecho. Árbol traqueobronquial principal permeable. Leve engrosamiento bronquial bilateral. Múltiples opacidades en vidrio ventilado de distribución predominantemente periférica, con compromiso de todos los lóbulos pulmonares, mayor en ambos lóbulos inferiores, asociado a focos de condensación en el segmento posterior del lóbulo superior derecho, superior y basal posterior del lóbulo inferior derecho. Opacidades en banda arciformes en lóbulo inferior derecho. El compromiso del parénquima pulmonar es de aproximadamente un 30%. No se observa derrame pleural. En las porciones visibles del abdomen se identifica contenido denso vesicular. Estructura ósea sin lesiones de aspecto agresivo.
Impresión diagnóstica: Examen sin evidencias de tromboembolismo pulmonar. Neumonía multifocal, con patrón altamente sugerente de COVID 19, en una etapa más tardía-residual. Adenopatías mediastínicas e hiliares y linfonodos prominentes, que pueden tener un origen reactivo. Ateromatosis aortocoronaria. Contenido denso vesicular, pudiese corresponder a barro biliar o a contratse por examen previo.